TC DE TÓRAX

DESCRIPCIÓN DE HALLAZGOS:
Árbol traqueo bronquial principal permeable. No se observa focos de condensación. Los nódulos descritos en el segmento basal posterior del lóbulo inferior derecho subpleural y en el segmento basal lateral inferior izquierdo (imagen 208 y 219) de 4 mm, sin cambios con respecto a estudio previo. Dos pequeños nódulos subpleurales de 3 mm, uno en el segmento lateral del lóbulo medio (imagen 157) y otro en el segmento posterior del lóbulo superior derecho (imagen 96), sin cambios con respecto a estudio previo. Imágenes aisladas enfisema centrolobulillar en el LSD, sin cambios. Persisten finas bandas atelectásicas del lóbulo medio y basales izquierdos y discretos engrosamientos pleurales apicales. Corazón de tamaño normal. No se observa derrame pericárdico. Grandes vasos mediastínicos de calibre y trayecto normales. No se observa linfonodos mediastínicos aumentados de tamaño. En el mediastino anterior se identifica tejido tímico, posiblemente por hiperplasia, también sin cambios. Esqueleto torácico sin lesiones óseas traumáticas ni infiltrativas evidentes.

IMPRESIÓN DIAGNÓSTICA:
Pequeños nódulos pulmonares bilaterales de naturaleza indeterminada, estables. Mínimo enfisema pulmonar.